TC de tórax
Hallazgos: Se obtiene contraste adecuado de la arteria pulmonar y sus ramas. En el extremo inferior de la rama interlobar izquierda, insinuándose hacia una rama segmentaria lingular se observa un pequeño defecto de llenado periférico de aproximadamente 3 mm sospechoso de un trombo adherido. Árbol tráqueo-bronquial principal permeable. Placas calcificadas en las paredes aorticas y en arterias coronarias. Pulmones bien insuflados, sin sombras de condensación ni nódulos. Derrame pleural laminar bilateral. No se observa linfonodos mediastínicos aumentados de tamaño. Corazón discretamente aumentado de tamaño normal. Relación VD/VI menor de 1.
Impresión: Imagen sospechosa de pequeño trombo periferico en rama segmentaria. Ateromatosis calcica aortica y coronaria.